Descripción de hallazgos: Vía aérea principal permeable. Los nódulos del lóbulo inferior izquierdo, el mayor de 6 mm en el segmento basal anteromedial (imágenes 171, 217, 222 y 245) no muestran variaciones. No han aparecido otros nódulos. No se observa focos de condensación, derrame pleural ni neumotórax. Superficies pleurales y pericardio sin alteraciones. Corazón de tamaño normal. Grandes vasos mediastínicos de trayecto y calibre normales. No se identifican adenopatías mediastínicas. Esqueleto torácico sin lesiones traumáticas ni destructivas.
Impresión diagnóstica: Nódulos sólidos en el lóbulo inferior izquierdo, de comportamiento benigno.